TC DE TÓRAX

HALLAZGOS:
Arbol traqueobronquial principal permeable. No se observan imágenes de condensación, derrame pleural ni neumotórax. La opacidad nodular del segmento lingular inferior permanece estable, actualmente mide 9 mm. Persiste banda parenquimatosa con el lóbulo superior derecho, asociado a algunos fenómenos de retracción, sin cambios significativos con respecto a examen previo. No se observan linfonodos mediastínicos aumentados de tamaño, algunos de ellos están calcificados, sin cambios con respecto a examen previo. Grandes vasos mediastínicos de calibre normal, la aorta ascendente mide 24 mm y el tronco de la arteria pulmonar 18 mm. Placas de ateroma calcificadas de arco aórtico y la arteria subclavia izquierda. Corazón de tamaño normal. Calcificación nodular mamaria derecha, con otra lineal posterior a ésta, sin cambios con respecto a examen previo. Persisten pequeñas zonas escleróticas en cuerpos vertebrales dorsales, sin cambios significativos con respecto a examen previo.

IMPRESIÓN DIAGNÓSTICA:
Nódulo lingular de naturaleza indeterminada, sin cambios con respecto a examen previo.